Tomografía computada de tórax
Hallazgos: Árbol traqueo-bronquial principal permeable, con escasas secreciones traqueales. Pulmones sin imágenes de condensación. Nódulos pulmonares y subpleurales sólidos de hasta 5 mm en el segmento posterior del LSD (imagen 16). Opacidad nodular en vidrio esmerilado basal posterior derecha de 5 mm (imagen 271). Engrosamiento pleuropulmonar apical bilateral, de aspecto cicatricial. En el subsegmento posterior del LSI se observan bronquiectasias quísticas y varicosas agrupadas y de distintos tamaños, de paredes finas, no identificando niveles hidroaéreos, nódulos ni masas circundantes. Superficie pericárdica sin alteraciones. Corazón de tamaño normal. Grandes vasos mediastínicos de trayecto y calibre normales. Placas de ateroma en la pared aórtica y algunos placas en arterias coronarias. No se observa linfonodos mediastínicos aumentados de tamaño. Esqueleto torácico sin lesiones destructivas ni infiltrativas evidentes. Pequeña imagen esclerótica de 8 mm en el octavo arco costal anterior derecho, que puede corresponder a la imagen nodular vista en radiografía previa.
Impresión: Pequeños nódulos pulmonares derechos inespecíficos. Secuelas pleuropulmonares apicales bilaterales, a izquierda asociadas bronquiectasias varicosas y quísticas sin signos de complicación.